Informe de TC de tórax

Hallazgos:
En el territorio vascular pulmonar no se observan evidentes defectos de llene que sugieran tromboembolismo. El tronco de la arteria pulmonar mide 30 mm de diámetro. Cámaras cardíacas de tamaño conservado, con relación ventrículo derecho-ventrículo izquierdo menor a uno. Como variante anatómica se observa tronco arterial braquiocefálico con origen común a arteria carótida común izquierda. Extensa área de ateromatosis aórtica y coronaria. Enfisema paraseptal y centrolobulillar extenso mayor hacia ápices pulmonares. Extensas imágenes de retículo y panal de predominio bibasales compatible con una enfermedad pulmonar intersticial (UIP). Aumento atenuación en vidrio esmerilado bilateral difuso. Proceso expansivo de aspecto infiltrativo-neoplásico hacia medial en el LID, que amputa el bronquio para el segmento superior del lóbulo inferior derecho y determina condensación con atelectasia de éste. La lesión se extiende sin límites definidos hacia la región hiliar, rodeando los bronquios intermediario y parcialmente el bronquio del lóbulo medio. También rodea parcialmente la arteria pulmonar derecha y se confunde con adenopatías hiliares y una gran adenopatía subcarinal de 3,5 cm. Existen además adenopatías prevasculares, paratraqueales bilaterales e hiliares izquierdas de hasta 3.7 cm. En el segmento basal posterior derecho se observa una masa de 3.8 cm, inferior a la condensación del segmento superior descrita. Leve derrame pleural derecho y laminar a izquierda. Pericardio sin alteraciones. Pequeña hernia hiatal por deslizamiento. Cambios degenerativos de la columna dorsal. Severa osteoartropatía de la articulación gleno-humeral bilateral mayor a derecha.

Impresión:
Lesión infiltrativa-neoplásica en el LID, con extensión hiliar. Atelectasia y condensación secundaria del segmento superior del LID. Masa de aspecto neoplásico periférica en el LID. Adenopatías mediastinicas e hiliares bilaterales. Leve derrame pleural bilateral. Enfisema asociado a fibrosis con patrón de UIP. El vidrio esmerilado extenso puede estar en contexto de una exacerbación de su enfermedad. Ateromatosis aorto-coronaria. Severos cambios degenerativos de la articulación gleno-humeral derecha.